TC de tórax
Descripción de hallazgos: Árbol traqueobronquial principal permeable. No se observan focos de condensación. Nódulo mixto de 17 mm en segmento basal lateral del LII (imagen 181, en examen previo 15 mm), de ubicación peribroncovascular, de contorno lobulado, con un componente sólido poco definido de aproximadamente 5 mm. Nódulo sólido del segmento posterior del lóbulo superior derecho de 6 mm (imagen 115) y pequeño nódulo de 3 mm en el segmento lateral del lóbulo medio (141), ambos sin variaciones. Bandas atelectásicas bibasales. Granuloma calcificado basal derecho de 5 mm y banda parenquimatosa apical derecha con calcificaciones, de aspecto secuelar Gruesa placa calcificada pleural basal posterior derecha de 17 mm. No se observa derrame pleural. Corazón de tamaño normal. Pericardio fino. Grandes vasos mediastínicos de calibre conservado. Arteria subclavia derecha aberrante, como variante anatómica. Finas calcificaciones parietales aórticas. Linfonodos mediastínicos menor a 10 mm y algunos linfonodos parcialmente calcificados en el hilio derecho. Esqueleto torácico sin lesiones de aspecto agresivo o infiltrativo. Calcificación del ligamento longitudinal anterior y cambios vertebrales, concordantes con antecedente de espondilitis anquilosante. Glándula tiroides levemente aumentada de tamaño con calcificaciones.
Impresión diagnóstica: Nódulo subsólido mixto en LII, de mayor tamaño, sospechoso de una lesión neoplásica. Pequeños nódulos pulmonares derechos sin cambios. Ateromatosis aórtica. Leve bocio.